Hallazgos:
Árbol tráqueo-bronquial principal permeable. Pulmones bien insuflados, sin imágenes de condensación. Atelectasia pasiva de los segmentos basales posterior y lateral de lobulo inferior derecho. No se observa derrame pleural ni neumotórax. No se identifica linfonodos mediastínicos aumentados de tamaño. Corazón de tamaño normal, sin derrame pericardico. Grandes vasos mediastínicos de trayecto y calibre normal. Ascenso de todo el estomago y segmento medio del colon transverso a la cavidad torácica por defecto de 6.8 cm.

Impresión diagnóstica:
Extensa hernia hiatal con ascenso de estomago a torax, asociado a atelectasia secundaria de segmentos basales de LID.